Tomografía computada de tórax

Hallazgos:
Árbol traqueo-bronquial principal permeable. Tubo endotraqueal a 20 mm de la carina. Aumento de atelectasias parciales de ambos lóbulos inferiores. No se observa neumotórax. Escaso derrame pleural bilateral, de similares características respecto a control de ayer. Corazón de tamaño normal. Neumomediastino de menor cuantía que examen previo. No se observan colecciones en el mediastino. Grandes vasos de calibre normal. Leve ateromatosis cálcica aórtica. Resto sin cambios.

Impresión:
Neumomediastino de menor cuantía respecto a examen previo Atelectasias parciales de ambos lóbulos inferiores. Resto sin cambios respecto a estudio previo.